TOMOGRAFÍA COMPUTADA DE TÓRAX

DESCRIPCIÓN DE HALLAZGOS:
Vía aérea central principal permeable. Han aumentado en número y extensión del compromiso por vidrio esmerilado, con algunos focos de morfología redondeada. También se han agregado focos de condensación y relleno alveolar bilaterales, de predominio periférico y hacia las bases pulmonares. No se observa derrame pleural ni neumotórax. Algunas adenopatías paratraqueales inferiores e hiliares derechas de hasta 12mm. Adenopatías axilares sin cambios. Corazón de tamaño normal. No se aprecia derrame pericárdico. Grandes vasos mediastínicos de trayecto y calibre normal. Tronco de arteria pulmonar y sus ramas principales evaluables en este estudio, permeables. Esqueleto torácico sin lesiones infiltrativas evidentes. Vía venosa central con extremo distal en unión cavo atrial.

IMPRESIÓN:
Aumento en número, densidad y extensión de las opacidades pulmonares bilaterales compatibles con neumonía covid 19 conocida. Resto sin cambios.